Informe de TC de tórax

Descripción de hallazgos:
Arbol traqueobronquial principal permeable. Insuflación pulmonar adecuada. No se observa neumotórax. No se observa foco de condensación. Las estructuras vasculares mediastínicas no presentan alteraciones. No se observa linfonodos mediatínicos aumentados de tamaño. Cámaras cardíacas de tamaño normal.